TC de tórax
Hallazgos: Adecuado contraste de la arteria pulmonar y sus ramas. No se observa defectos de llenado en el árbol arterial pulmonar compatibles con trombos. Tronco de la arteria pulmonar de 21 mm de diámetro. Cámaras cardiacas de tamaño conservado, con relación VD/VI < 1. Ateromatosis aórtica y coronaria. No se observa linfonodos mediastínicos aumentados de tamaño. Superficies pleurales y pericardio sin alteraciones. Árbol traqueo-bronquial principal permeable. Dilataciones bronquiales cilíndricas bilaterales. Pulmones sin imágenes de condensación ni nódulos sospechosos. Enfisema centrolobulillar en trazas. Esqueleto torácico sin lesiones traumáticas ni infiltrativas. Disminución de altura de cuerpos vertebrales dorsales medios e inferiores y lumbares superiores.
Impresión: No se evidencia tromboembolismo pulmonar. Algunas bronquiectasias bilaterales. Ateromatosis aórtica y coronaria.